TC de tórax
Hallazgos: Arbol tráqueo bronquial principal permeable. Pulmones adecuadamente insuflados. La opacidad focal en vidrio esmerilado lingular se observa de menor tamaño y menor densidad respecto al estudio previo. No se identifican nódulos pulmonares mayores a 5 mm. Superficies pleurales sin alteraciones. Corazón de tamaño normal. Pericardio sin alteraciones. Grandes vasos mediastínicos de trayecto y calibre conservados. No se observan linfonodos mediastínicos aumentados de tamaño. Esqueleto torácico sin alteraciones.
Impresión: Control de opacidad focal en vidrio esmerilado lingular, de menor tamaño y densidad respecto al examen previo.